TC de tórax
Descripción de hallazgos: Árbol traqueo-bronquial principal permeable. Ocupación por secreciones en bronquios del lóbulo inferior izquierdo. Leve aumento atenuación en vidrio esmerilado peribronquial y periférico en el lóbulo inferior izquierdo. No se observan focos de condensación. Nódulos pulmonares bilaterales (al menos 11), el mayor de ellos a derecha ubicado en el lóbulo inferior (imagen 241) y izquierdo también en el lóbulo inferior (imagen 272). Pequeños granulomas calcificados. Linfonodo en la cisura mayor izquierda. Atelectasias lineales en el lóbulo medio aspecto residual. Escasas imágenes de enfisema. Superficies pleurales y pericardio sin alteraciones. Corazón de tamaño normal. Grandes vasos mediastínicos de trayecto y calibre normales. Calcificación parietal en arco aórtico y aorta abdominal. No se observan linfonodos mediastínicos aumentados de tamaño. Esqueleto torácico sin lesiones traumáticas ni infiltrativas evidentes.
Impresión: Opacidades en vidrio esmerilado y secreciones bronquiales en el lóbulo inferior izquierdo, de aspecto inflamatorio-infeccioso. Nódulos pulmonares bilaterales de naturaleza indeterminada. Se sugiere controlar.